TC DE TÓRAX

HALLAZGOS:
Vía aérea principal permeable. Focos de vidrio esmerilado periféricos en los segmentos superior y, en menor medida, basal posterior del lóbulo inferior izquierdo. No se observa focos de condensación ni nódulos pulmonares de carácter sospechoso. Tampoco derrame pleural. Grandes vasos mediastínicos de calibre normal. Corazón de tamaño normal. No se observan derrame pericárdico. Pequeña calcificación axilar derecha, inespecífica. Sin lesiones óseas de carácter agresivo.

IMPRESIÓN DIAGNÓSTICA:
Focos de vidrio esmerilado en el lóbulo inferior izquierdo, de aspecto inflamatorio - infeccioso, con patrón inespecífico para Covid 19.